TC de tórax

Hallazgos:
Árbol tráqueo-bronquial principal permeable. No se observan imágenes de condensación. Nódulo de 4 mm en el segmento superior del lóbulo inferior izquierdo (imagen 154). Derrame pleural marginal derecho, no tabicado y mínimo derrame izquierdo Corazón de tamaño normal. Grandes vasos mediastínicos de trayecto y calibre normales. Linfonodos hiliares y mediastínicos de tamaño normal. No se observan lesiones de carácter agresivo en el esqueleto torácico. Nódulo hipovascular en el lóbulo tiroideo izquierdo.

Impresión:
Escaso derrame pleural bilateral. Pequeño nódulo izquierdo inespecífico. Nódulo tiroideo izquierdo.